Informe de TC de tórax
Hallazgos: Tráquea y bronquios principales permeables y de calibre normal. En el lóbulo superior derecho se observa una opacidad lineal de aspecto residual. En el segmento posterior del lóbulo inferior derecho se visualiza un nódulo subpleural no calcificado de 10 mm de diámetro. Adyacente a la cisura mayor izquierda se observa un nódulo de 5.5 mm y en el segmento antero medial del lóbulo inferior izquierdo un pequeño nódulo de 3 mm. No se observan focos de condensación ni signos de enfermedad intersticial. Superficies pleurales normales. Grandes vasos de configuración y calibre conservado. Corazón de tamaño normal. No se observan linfonodos hiliares o mediastínicos aumentos de tamaño.
Impresión: Nódulos pulmonares de aspecto tomográfico indeterminado. Se sugiere controlar.